Tomografía computada de tórax

Hallazgos:
El árbol traqueobronquial principal permeable. Estructuras vasculares mediastínicas sin alteraciones. No se observa linfonodos mediastínicos aumentados de tamaño. Pulmones de volumen conservado. No se observa patrón sugerente de fibrosis pulmonar. Fina imagen lineal de aspecto residual en el segmento basal posterior del lóbulo inferior izquierdo. No se observa derrame pleural. Cámaras cardiacas de tamaño normal. No se observa derrame pericárdico.

Impresión:
Examen sin hallazgos patológicos significativos.